Informe de TC de tórax
Hallazgos: Tráquea y bronquios permeables, de calibre conservado. Parénquima pulmonar de estructura normal. Opacidad lineal de aspecto atelectásico subsegmentario basal posterior bilateral. No se observa derrame pleural. Grandes vasos de trayecto y calibre conservado. Corazón de tamaño normal. Linfonodos hiliares y mediastínicos sin alteraciones. No se identifican lesiones óseas traumáticas.